INFORME DE TC DE TÓRAX

HALLAZGOS:
Examen técnicamente adecuado, con buena opacificación de la arteria pulmonar y sus ramas. No se observan defectos de llene en el árbol arterial pulmonar compatibles con trombos. Tronco de la arteria pulmonar de 20 mm de diámetro. Cámaras cardiacas de tamaño conservado, con relación VD/VI < 1. Ateromatosis mixta de la aorta, con placas blandas irregulares en la porción descendente, sin imágenes de flap de disección ni ulceras. Adenopatías mediastínicas de hasta 12 ml en situación paratraqueal, algunas de ellas con calcificaciones gruesas. Árbol traqueo-bronquial principal permeable. No se visualizan imágenes de condensación, derrame pleural, neumotórax ni nódulos pulmonares de aspecto sospechoso. Nódulo calcificado de 2,5 mm, en situación subpleural en el segmento posterior del lobulo inferior izquierdo. Tenue opacidad en vidrio esmerilado subpleural del segmento anterior del lóbulo inferior derecho. Finas bandas atelectásicas basales de aspecto hipoventilatorio. Esqueleto torácico sin lesiones de aspecto infiltrativo. Espondilosis dorsal

IMPRESIÓN:
Examen sin evidencias de tromboembolismo pulmonar. Ateromatosis mixta de la aorta. Adenopatías mediastínicas bilaterales, algunas de ellas calcificadas. Tenue opacidad parenquimatosa del lóbulo inferior derecho subpleural inespecífica. Se sugiere controlar.